TOMOGRAFÍA COMPUTADA DE TÓRAX

HALLAZGOS:
Extenso enfisema de partes blandas cervical, torácico alto y axilar izquierdo que se contacta a nivel del opérculo torácico con el mediastino, disecando también el mediastino. Árbol tráqueo-bronquial principal permeable. Se observa pequeña solucion de continuidad de la pared posterior de la traquea inmediatamente por encima de la union esterno clavicular Grandes vasos mediastínicos de trayecto y calibre normal. Pulmones bien insuflados, sin sombras de condensación ni nódulos. No se observa derrame pleural. No se observa linfonodos mediastínicos aumentados de tamaño. Corazón de tamaño normal. Leve neumoperitoneo en hipocondrio izquierdo

IMPRESIÓN DIAGNÓSTICA:
Neumomediastino y extenso enfisema de partes blandas cervico toracico secundario a defecto en la pared posterior de la traquea Neumoperitoneo leve.